TC DE TÓRAX
HALLAZGOS: Tráquea y bronquios principales permeables. Cambios quirúrgicos en el pulmón derecho. Los nódulos apicales del pulmón derecho miden 9 y 6 mm (previo de 7 y 3 mm, imágenes 52 y 48). Una opacidad en vidrio esmerilado de 8 mm también en la región apical actualmente corresponde a un nódulo sólido bien definido de 5 mm (imagen 67). Tres nódulos de leve mayor tamaño, el mayor de 7 mm versus 6 mm en examen previo (imagen 79). Han aparecido algunas opacidades en vidrio esmerilado peribroncovasculares en la língula y en el lóbulo inferior izquierdo. El foco de condensación adyacente al muñón bronquial derecho permanece sin variaciones. No se observa derrame pleural. Superficie pleural lisa. Grandes vasos mediastínicos permeables y de calibre conservado. Placas de ateroma calcificadas parietales aórticas y en troncos supraaórticos. Corazón de tamaño normal. Calcificaciones en arterias coronarias. No se observa derrame pericárdico. Linfonodos mediastínicos menores de 10 mm, sin cambios. Elementos de artrodesis en columna dorsolumbar.
IMPRESIÓN DIAGNÓSTICA: Leve aumento de tamaño de los nódulos pulmonares derechos. Focos de vidrio esmerilado pulmonares izquierdos, que pueden ser de origen inflamatorio. Resto del estudio sin variaciones.